Tomografía computada de tórax
Hallazgos: Árbol traqueo-bronquial principal permeable. Pulmones adecuadamente insuflados. Condensación en el segmento medial del lóbulo medio. Nódulos centrolobulillares confluentes en el segmento basal posterior del lóbulo inferior derecho asociado a opacidades mal definidas en vidrio esmerilado. Cavidad aérea apical derecha, con borde caudal con material de sutura, de aspecto residual. Cambios post-quirúrgicos con material de sutura apicales izquierdos. No se observa neumotórax ni derrame pleural. Superficies pleurales y pericardio sin alteraciones. Corazón de tamaño normal. Grandes vasos mediastínicos de trayecto y calibre normales. No se observan linfonodos mediastínicos aumentados de tamaño. Esqueleto torácico sin lesiones.
Impresión: Condensación del segmento medial del lóbulo medio e imágenes de relleno alveolar y vidrio esmerilado basales posteriores derechas, que impresionan de problable origen infeccioso. Cambios post-quirúrgicos en ambos ápices pulmonares, con cavidad aérea residual apical derecha.